TOMOGRAFÍA COMPUTADA DE TÓRAX
HALLAZGOS: Ha disminuido levemente de tamaño la colección hidroaérea en mediastino anterior presentando un drenaje ingresando por la zona cervical derecha y otro por la región subxifoidea derecha. Persisten los cambios inflamatorios adyacentes, agregándose burbujas de aire en el tejido adiposo epicárdico a derecha. Se ha reposicionado el drenaje pleural derecho hacia basal y posterior. El derrame pleural basal ha disminuido, sin embargo, se han agregado lóbulos de derrame en la región superior, el mayor de hasta 26 ml en volumen aprox. Persiste el pequeño neumotórax apical derecho. Disminución del enfisema de partes blandas derechas. Sonda enteral con extremo distal en duodeno. Drenaje cervical anterior sin cambios Resto del estudio sin cambios significativos.
IMPRESIÓN DIAGNÓSTICA: Control de mediastinitis, con leve disminución de tamaño de colección hidroaérea. Derrame pleural derecho loculado con las características descritas.